TC de tórax

Descripción de hallazgos:
Árbol traqueo-bronquial principal permeable. Enfermedad pulmonar difusa caracterizada bronquiectasias y bronquiolectasias por tracción, mayor en lóbulos superiores y opacidades en vidrio esmerilado bilaterales, todo este compromiso de predominio peribroncovascular. No se observa panalización. Algunos quistes pulmonares en el pulmón izquierdo de hasta 20 mm. No se observa nódulos pulmonares sospechosos, Superficies pleurales y pericardio sin alteraciones. Corazón de tamaño normal. Grandes vasos mediastínicos de trayecto y calibre normales. Ateromatosis calcificada aortica. Adenopatías paratraqueales derechas de hasta 11 mm. Esqueleto torácico sin lesiones traumáticas ni infiltrativas evidentes. Epondilosis dorsal. Tiroides heterogénea, con pequeños nódulos hipodensos. Hernia hiatal por deslizamiento.

Impresión diagnóstica:
Enfermedad pulmonar difusa con algunos elementos de fibrosis, con patrón inconsistente con UIP. Considerar neumonitis por hipersensibilidad crónica. Adenopatías mediastínicas derechas. Ateromatosis aortica. Hernia hiatal.